Tomografía computada de tórax

Descripción de hallazgos:
Se logra adecuada opacificación de arteria pulmonar y sus ramas segmentarias. No se observan defectos de llene sugerentes de trombos. Arteria pulmonar a nivel de la bifurcación de calibre normal (28mm). Cámaras cardiacas de tamaño normal, con relación VD/VI menor a 1, sin desviación septal. Calcificaciones de los ostia coronarios. Leve derrame pericárdico. Grandes vasos mediastínicos de calibre normal, con placas de ateroma calcificadas en arco aórtico. Como variante de la normalidad se identifica arteria subclavia derecha aberrante. Árbol tráqueo-bronquial principal permeable. Pulmones regularmente insuflados, con atelectasias subsegmentarias bibasales. Derrame pleural bilateral de leve cuantía, más prominente a derecha. No se observa linfonodos mediastínicos mayores de 10 mm. Nódulo hipodenso tiroideo derecho de 7 mm. Deslizamiento de parte del fondo gástrico a la cavidad torácica.

Impresión:
Examen sin evidencias de tromboembolismo pulmonar. Leve derrame pericardico y pleural bilateral. Atelectasias subsegmentarias bibasales. Nódulo tiroideo derecho que se sugiere caracterizar con ecografía. Hernia hiatal por deslizamiento.